TC de tórax
Hallazgos: Tráquea y bronquios principales permeables. Algunas bronquiectasias cilíndricas en el segmento medial del lóbulo medio y en la língula. Grandes vasos mediastínicos de trayecto y calibre normal. Pulmones bien insuflados, sin imágenes de condensación ni nódulos aspecto sospechoso. Pequeños nódulos centrolobulillares mal definidos en el segmento posterior del lóbulo superior derecho, lóbulo medio, segmento superior del lóbulo inferior derecho y especialmente en la língula, varios con distribución en "árbol en brote". Enfisema paraseptal leve, de hasta 20 mm de diámetro en segmento apicoposterior del lóbulo superior izquierdo. No se evidencia signos de enfermedad intersticial. Atelectasia parcial lingular y en segmento medial del lóbulo medio. No se observa derrame pleural. No se observa linfonodos mediastínicos aumentados de tamaño. Corazón de tamaño normal. No se observa derrame pericárdico. Calcificaciones parietales marginales en arterias coronarias y en aorta ascendente. Tiroides disminuida de tamaño, con calcificación gruesa en lóbulo izquierdo, de 5 mm. Esqueleto torácico sin lesiones traumáticas ni destructivas.
Impresión: Signos de bronquiolitis infecciosa bilateral. Bronquiectasias bilaterales. Leve enfisema pulmonar. Nódulo tiroideo calcificado. Ateromatosis aortocoronaria.